TC de tórax

Hallazgos:
Tráquea y bronquios permeables, de calibre normal. Desviación del mediastino a derecha. Disminución global del volumen pulmonar derecho asociado a densidades lineales irregulares de predominio periférico y focos de enfisema paraseptal. Escasas bronquioloectasias por tracción. No se observa panalización. Pulmones sin imágenes de condensación ni nódulos sospechosos. Nódulo calcificado de 3 mm en el segmento anterior del LSI (imagen 42). Bandas parenquimatosas densas en la língula. Corazón de tamaño normal. Ausencia de arteria pulmonar derecha. Resto de los grandes vasos mediastínicos de trayecto y calibre normales. Leve ateromatosis aórtica. Superficies pleurales y pericardio sin alteraciones. No se observan linfonodos mediastínicos aumentados de tamaño. Esqueleto torácico sin lesiones traumáticas ni infiltrativas evidentes.

Impresión:
Ausencia de arteria pulmonar derecha. Disminución de volumen pulmonar derecho asociado a elementos de fibrosis. Leve ateromatosis aórtica.